Tomografía computada de tórax

Hallazgos:
Examen tomado en espiración. Árbol traqueo-bronquial principal permeable. No han aparecido imágenes de condensación ni nódulos pulmonares. Superficies pleurales y pericárdica sin alteraciones. Corazón levemente aumentado de tamaño, por leve dilatación del VD Grandes vasos mediastínicos de trayecto y calibre normales. Placas de ateroma calcificadas en el arco aórtico, sin cambios. No se observa linfonodos mediastínicos aumentados de tamaño. Esqueleto torácico sin lesiones destructivas ni infiltrativas evidentes. Catéter venoso central derecho con extremo distal insinuado en ventrículo derecho.

Impresión:
Examen sin evidencias de diseminación torácica de primario conocido, ni cambios significativos respecto estudio previo.